Informe de TC de tórax
Descripción de hallazgos: No se observan defectos de llene sugerentes de trombos a nivel de arteria pulmonar y ramas segmentarias.. Arteria pulmonar a nivel de la bifurcación de calibre normal. Cámaras cardiacas de tamaño normal, sin desviación de septo y con relación VD/VI menor a 1. Grandes vasos mediastínicos de trayecto y calibre normal. Ocupación del lumen del bronquio lobar inferior izquierdo, posiblemente por tapón mucoso. Condensación del segmento basal posterior del LII. Leve derrame pleural izquierdo. No se observa linfonodos mediastínicos aumentados de tamaño. Nodulo solido de 22 mm de diametro en la region supraescapular derecha. Elementos de artrodesis en la columna torácica proximal y columna dorso-lumbar. Lesiones líticas vertebrales, costales y esternales. Fractura del quinto arco costal derecho,
Impresión diagnóstica: Examen negativo para tromboembolismo pulmonar. Condensación del segmento basal posterior del LII, asociado a ocupación del lumen del bronquio lobar inferior, posiblemente por tapón mucoso. Leve derrame pleural izquierdo. Lesiones líticas en columna dorsal.